Hallazgos:
Tráquea y bronquios principales permeables. No se observan focos de condensación. Nódulos pulmonares de similar tamaño en relación a estudio tomográfico previo. No han aparecido nuevos nódulos. Pleuras y pericardio normales. Corazón de tamaño normal. Linfonodos mediastínicos e hiliares menores a 10 mm en su eje menor. Esqueleto torácico sin lesiones infiltrativas ni traumáticas evidentes. Grandes vasos mediastínicos de calibre y trayecto conservado. Placas de ateromas calcificadas en aorta. Pequeños nódulo tiroideos derechos hipodensos.

Impresión diagnóstica:
Nódulos pulmonares bilaterales, sin cambios respecto a TC previa. Ateromatosis aórtica. Nódulos tiroideos derechos.